TOMOGRAFÍA COMPUTADA DE TÓRAX
HALLAZGOS: Examen técnicamente adecuado, con buena opacificación de la arteria pulmonar y sus ramas. No se observan defectos de llene en el árbol arterial pulmonar compatibles con trombos. Tronco de la arteria pulmonar de 28 mm de diámetro. Corazón de tamaño aumentado a expensas principalmente crecimiento auricular. Relación VD/VI < 1. Grandes vasos mediastínicos sin alteraciones. Se observa reflujo del medio de contraste a las venas suprahepáticas No se observan linfonodos mediastínicos aumentados de tamaño. Ascenso del hemidiafragma derecho Superficies pleurales y pericardio sin alteraciones. Árbol traqueo-bronquial principal permeable. Pulmones hipoinsuflados. Atelectasia parcial del lóbulo inferior derecho No se identifican focos de condensación ni nódulos sospechosos. Mínimo enfisema centrolobulillar Incurvación escoliótica de convexidad derecha. Esqueleto torácico sin lesiones traumáticas evidentes.
IMPRESIÓN: Examen sin evidencias de tromboembolismo pulmonar. Cardiomegalia. Reflujo del medio de contraste a las venas suprahepáticas, sugerente de insuficiencia cardíaca. Atelectasia parcial del lóbulo inferior derecho. Mínimo enfisema.